Informe de TC de tórax
Descripción de hallazgos: Vía aérea principal permeable. Leve enfisema paraseptal y centroacinar. No se observan focos de condensación. Nódulo de 4 mm en el segmento ápico-posterior del lóbulo superior izquierdo (imagen 101). No se identifica derrame pleural ni pericárdico. Corazón de tamaño normal. Grandes vasos mediastínicos permeables y de calibre normal. No se observan linfonodos mayores de 10 mm. No se identifican lesiones óseas de aspecto agresivo. Esófago de calibre normal. Tiroides de tamaño normal, con nódulo hipodenso de 3 mm en el lóbulo derecho. Riñón izquierdo con quiste simple de 5 mm en el tercio superior y litiasis de 3 mm en el tercio medio, no obstructiva.
Impresión diagnóstica: Leve enfisema pulmonar. Pequeño nódulo tiroideo. Litiasis no obstructiva y quiste simple renales izquierdos.